Tomografía computada de tórax
Hallazgos: Tráquea y bronquios principales permeables de calibre normal. No observo bronquiectasias. Pequeñas opacidades lineales, calcificadas en lóbulo superior derecho de aspecto residual. No observo masas pulmonares ni nódulos sospechosos. El corazón y los vasos del mediastino son de calibre y trayecto normales. No observo adenopatías mediastínicas, no hay derrames pleural ni pericárdico.
Impresión: Examen sin hallazgos de significado patológico.